Informe de TC de tórax
Descripción de hallazgos: Vía aérea principal permeable, con algunas secreciones en bronquio fuente derecho y bronquio intermedio. Mejor insuflación pulmonar, con resolución de las atelectasias parciales de los lóbulos medio e inferior derecho, persistiendo solo algunas bandas en lóbulo medio y compromiso subsegmentario basal medial y basal posterior. Persisten similares las atelectasias subsegmentarias en el lóbulo inferior izquierdo. No se han agregado focos de condensación. Leve engrosamiento septal liso pulmonar bilateral, sin cambios. Mínimo derrame pleural derecho, laminar. A izquierda no se observa derrame pleural. Tronco arterial pulmonar de 30 mm. Calcificaciones parietales en la aorta y en arterias subclavias. Corazón de tamaño normal. Calcificaciones coronarias. No se observa derrame pericárdico. Linfonodos mediastínicos de tamaño conservado, algunos derechos calcificados. Resto sin cambios.
Impresión diagnóstica: Disminución del compromiso atelectásico de lóbulos medio e inferior derecho. Persisten las opacidades basales izquierdas de aspecto atelectásico, sin variación significativa. Algunos signos de edema pulmonar, que no han variado significativamente. Mínimo derrame pleural derecho. Ateromatosis aortocoronaria y de troncos supraaórticos.